TOMOGRAFÍA COMPUTADA DE TÓRAX
HALLAZGOS: Dilatación de ambas ramas de la arteria pulmonar. No se observan defectos de llene sugerentes de trombos. Pequeño aneurisma focal en el arco aórtico alcanzando un diámetro de 3 cm. Ectasía de la aorta descendente (28 mm de diámetro). Extenso compromiso ateromatoso aórtico. Engrosamiento y calcificación de velos de la válvula mitral. Dilatación de la aurícula izquierda. Calcificaciones en el plano valvular aórtico. Calcificaciones en territorio de arterias coronarias. Extenso derrame pleural a izquierda con atelectasia pasiva en el parénquima pulmonar adyacente Enfisema pulmonar centrolobulillar y paraseptal. No se observan masas pulmonares.